TOMOGRAFÍA COMPUTADA DE TÓRAX
HALLAZGOS: Adecuado contraste de la arteria pulmonar y sus ramas. No se observa defectos de llene sugerentes de trombos. Tronco de la arteria pulmonar de calibre normal. Corazón de tamaño normal, con adecuada relación entre sus cámaras. No se observa derrame pericárdico. Aorta torácica permeable y de calibre normal. No se observa adenopatías mediastínicas ni derrame pleural. Vía aérea principal permeable. No se observa focos de condensación. Atelectasias subsegmentarias bibasales. Nódulo en vidrio esmerilado en el segmento apicoposterior de lóbulo superior izquierdo de 6 mm (imagen 54). Nódulo calcificado en el lóbulo superior derecho, benigno. No se observa lesiones óseas traumáticas o infiltrativas. Nódulo sólido de 9 mm en región mamaria derecha.
IMPRESIÓN: Sin evidencias de tromboembolismo pulmonar. Pequeño nódulo pulmonar en vidrio esmerilado en el lóbulo superior izquierdo, de naturaleza indeterminada. Se sugiere controlar en 6-12 meses. Nódulo mamario derecho, inespecífico.